TC de tórax
Descripción de hallazgos: Árbol traqueo-bronquial principal permeable. Parénquima pulmonar sin imágenes de condensación ni nódulos de carácter sospechoso. Superficies pleurales y pericardio sin alteraciones. Corazón de tamaño conservado. Calcificación del anillo de la válvula mitral. Calcificación de la arteria coronaria DA. Varices gastroesofágicas prominentes que ascienden hasta el nivel de la carina. Grandes vasos mediastínicos de trayecto y calibre normales. Calcificaciones parietales aórticas. No se observa linfonodos mediastínicos aumentados de tamaño. No se aprecia lesiones óseas traumáticas ni destructivas. Signos de daño hepático crónico con hipertensión portal y masa hepática derecha conocida.
Impresión: Sin evidencias de diseminación torácica de primario conocido. Várices gastroesofágicas. Ateromatosis aortocoronaria.